Hallazgos:
Tubo endotraqueal con extremo distal a 3,7 cm de la carina, el cuff impresiona sobredistendido. Tráquea y bronquios principales con algunas imágenes de impactación mucosa, permeables, aumentados de calibre. Engrosamiento liso del intersticio periférico y, en menor medida, del axial. Enfisema pulmonar leve paraseptal y centrolobulillar. Algunas opacidades intersticiales periféricas basales, con escasas bronquiolectasias por tracción. Atelectasia parcial basal posterior izquierda y subsegmentaria basal derecha. Algunos nódulos mal definidos peribronquiolares bilaterales de hasta 6 mm. Nódulos calcificados en segmento anterior lóbulo superior derecho y basal lateral del lóbulo inferior izquierdo (imagen 97, 211), benignos. Discreto derrame pleural bilateral. Pericardio sin alteraciones. Cardiomegalia global. Calcificaciones coronarias. Ateromatosis aórtica difusa. Dilatación de la aorta descendente, mide 43 x 44 mm a la altura del seno coronario y 40 x 54 mm en su porción infradiafragmática. Calcificaciones en el origen de vasos supraaórticos. Dilatación del tronco de la arteria pulmonar, mide 36 mm. Linfoadenopatía subaórtica (grupo 5) de 11 mm. Esqueleto torácico sin lesiones traumáticas ni infiltrativas evidentes. Espondilosis multisegmentaria. Desviación escoliótica de convexidad izquierda de la columna dorsal. Excreción de medio contraste en las vías urinarias asociado a dilatación pieloureteral leve a moderada izquierda. Algunos focos de adelgazamiento cortical renal bilateral de aspecto cicatricial y quistes corticales bilaterales.

Impresión diagnóstica:
Signos sugerentes de congestión pulmonar. Dilatación de tronco de arteria pulmonar, sugerente de hipertensión pulmonar. Nódulos pulmonares bilaterales, posiblemente en contexto de congestión pulmonar. Cardiomegalia. Ateromatosis coronaria y aórtica difusa, con aneurismas de aorta descendente. Enfisema pulmonar y signos de fibrosis pulmonar leve.